Hallazgos: Moderado neumotórax libre derecho asociado a derrame pleural tabicado con burbujas aéreas en su espesor. Atelectasia del lóbulo inferior de ese lado. Leve a moderado derrame pleural izquierdo, con atelectasia pasiva de segmentos posteriores del lóbulo inferior. Ascenso gástrico por el mediastino posterior con sonda enteral en su interior. Pérdida de definición de la pared del estómago en la región superior, aumento de la densidad del tejido adiposo circundante en su tercio proximal y una fístula gastro-cutánea que se extiende desde el estómago ascendido, en el nivel del arco aórtico, hasta la región cervical izquierda. En la zona de perforación se observa líquido a modo de una colección que mide 3 x 2.5 cm aprox. Hay algunas burbujas aéreas en el mediastino medio y posterior, de escasa cuantía. Vasos mediastínicos permeables, de calibre y trayecto normales. La arteria pulmonar mide 20 mm a nivel del tronco. Linfonodos paratraqueales derechos superiores y en la ventana aorto-pulmonar levemente aumentados de tamaño. Corazón de tamaño normal. Mínima cantidad de líquido pericárdico. Leve enfisema de las partes blandas de la pared torácica.
Impresión diagnóstica: Hidroneumotórax derecho de moderada cuantía. Moderado derrame pleural izquierdo. Signos de perforación y mediastinitis post-operatoria con fístula gastro-cutánea a nivel cervical izquierdo Mínima cantidad de líquido pericárdico.